Tomografía computada de tórax

Hallazgos:
Aorta torácica de calibre y trayecto conservados en todos sus segmentos. Aisladas placas de ateroma calcificadas periféricas, no estenóticas. Tronco de la arteria pulmonar de 25 mm de diámetro. Los restantes grandes vasos mediastínicos también son de trayecto y calibre normales. Corazón de tamaño normal. Linfonodos mediastínicos de tamaño normal. Superficies pleurales y pericardio sin alteraciones. Árbol traqueo-bronquial principal permeable. Pulmones adecuadamente insuflados, sin imágenes de condensación ni nódulos mayores a 4 mm. En el lóbulo tiroideo izquierdo se visualiza un nódulo hipodenso. Esqueleto torácico sin lesiones traumáticas ni infiltrativas evidentes.

Impresión:
Examen sin evidencias de síndrome aórtico agudo. Leve ateromatosis cálcica de la aorta torácica. Nódulo tiroideo izquierdo, que se sugiere caracterizar con ecografía.